Informe de TC de tórax
Hallazgos: Árbol traqueo-bronquial principal permeable. Pulmones hipoinsuflados, identificándose opacidades reticulares periféricas bilaterales, de predominio bibasal posterior asociado a tenues opacidades en vidrio esmerilado, hallazgos que impresionan en el cotexto de hipoinsuflación pulmonar. Nódulo pulmonar calcificado de 3 mm en el segmento superior del LID. Corazón de tamaño normal. No se observa derrame pericardico. Grandes vasos mediastínicos de trayecto y calibre normales. No se observan linfonodos mediastinicos mayores de 10 mm. No se observa derrame pleural ni neumotórax. Fracturas del arco posterior de la 2ª , 3° y 4ª costillas derechas. Fractura del tercio medial de la clavícula derecha, bien alineada.
Impresión: Fracturas costales derechas múltiples. Fractura de la clavícula derecha.